TC de tórax
Hallazgos: Árbol tráqueo-bronquial principal permeable. Han aparecido algunos nodulos pulmonares nuevos y varios de los preexistentes han aumentado de tamaño. Han aumentado de tamaño las adenopatías paratraqueales superior, inferior y sub carinales, aortopulmonares, paraaórticos y en ambos hilios pulmonares. Grandes vasos mediastínicos de trayecto y calibre normal. No se observa derrame pleural ni derrame pericardico. Corazón de tamaño normal. Persiste una lesión lítica bien delimitada en el tercer arco costal derecho y una lesión esclerótica en el quinto arco costal anterior derecho, sin cambios En el sexto cuerpo vertebral dorsal se observa una lesión esclerótica mal delimitada, sin cambios
Impresión: Lesiones nodulares pulmonares y adenopatías mediastinicas e hiliares, las que han aumentado de tamaño con respecto a control previo